Tomografía computada de tórax
Hallazgos: Árbol traqueo-bronquial principal sin alteraciones. No se observan imágenes de condensación ni nódulos. Atelectasias subsegmentarias basales derechas. Leve derrame pleural bilateral, que no estaba presente en examen previo. Corazón de tamaño normal. Pericardio sin alteraciones. Grandes vasos mediastínicos de trayecto y calibre normales. Reservorio de quimioterapia con extremo distal del catéter en vena cava superior. No se observan linfonodos mediastínicos aumentados de tamaño. Sonda enteral con su extremo distal infradiafragmático. Imágenes quísticas bilaterales en el tejido mamario, la mayor de ellas de 19 mm a izquierda. Nódulo tiroideo sin cambios. Esqueleto torácico sin lesiones traumáticas ni destructivas.
Impresión diagnóstica: Leve derrame pleural bilateral. Lesiones quísticas mamarias bilaterales. Nódulo tiroideo sin cambios.